Antecedentes clínicos de Ca testicular etapa II en quimioterapia. Se dispone de tomografía computada del 3 de octubre del 2018 para comparar. Hallazgos. Tráquea y bronquios de calibre normal, permeables. Discreto vidrio esmerilado y engrosamiento intersticial periférico bibasal, mayor en el lóbulo inferior derecho no visible en estudio previo, que persiste en adquisición en prono. No se identifican áreas de condensación. No se han agregado nódulos pulmonares. Persisten nódulos calcificados benignos, sin cambios. No hay evidencias de derrame pleural. Corazón de tamaño normal. Arteria pulmonar y aorta de calibre conservado. No se identifica adenopatías en mediastino. Reservorio de quimioterapia con catéter con extremo distal en vena cava superior. No se han agregado lesiones óseas.
Impresión: Examen sin evidencias de diseminación al tórax por su enfermedad de base. Discreto compromiso intersticial pulmonar bibasal que puede corresponder a toxicidad por fármacos.